Tomografía computada de tórax

Hallazgos:
Vía aérea central principal permeable. Estudio limitado por artefacto de movimiento respiratorio e hipoinsuflación. En éstas condiciones no identifico focos de condensación ni masas pulmonares. Corazón de tamaño normal. Extensas calcificaciones en vasos coronarios. Aorta torácica de calibre normal, con placas ateromatosas calcificadas. Troncos supraaórticos son permeables y de origen convencional, con algunas calcificaciones. Tronco de la arteria pulmonar de calibre normal. Pericardio fino, sin derrame. No se observa derrame pleural. No identifico linfonodos mediastínicos mayores de 10 mm. Esqueleto torácico sin lesiones agresivas evidentes. Cambios degenerativos en columna dorsal. Secuelas de fracturas consolidada de arcos costales posteriores izquierdos bajos.

Impresión diagnóstica:
Ateromatosis aórtica, coronaria y de vasos supraaórticos.